TC de tórax

Hallazgos:
Árbol traqueo bronquial principal permeable. Nódulos sólidos pulmonares bilaterales, el mayor de 7 mm, subpleural en segmento basal lateral del LII, sin cambios en número ni tamaño con respecto a exámenes previos. No se observa focos de condensación. Grandes vasos mediastínicos de trayecto y calibre normales. Engrosamiento pleural basal izquierdo y material quirúrgico bibasal, sin variaciones. No se observa derrame pleural ni neumotórax. Linfonodos mediastínicos de tamaño normal. Corazón de tamaño normal. No se observa derrame pericárdico. Signos de mastectomía izquierda. Esqueleto torácico sin lesiones destructivas. Leve incurvación escoliótica de columna dorsal de convexidad izquierda.

Impresión:
Examen sin cambios significativos con respecto a estudio previo.